Tomografía computada de tórax

Antecedentes:
Tabaquismo. Neumonía derecha de lenta evolución.

Hallazgos:
Tráquea y bronquios permeables. Leve engrosamiento de paredes bronquiales. Enfisema pulmonar moderado centrolobulillar mayor en las regiones superiores. Se han resuelto los focos de relleno alveolar y vidrio esmerilado en el pulmón derecho. Se observan algunos signos inflamatorios bronquiales en el lóbulo medio que estaban presente también en estudio anterior. Se han agregado focos de relleno alveolar en el lóbulo superior izquierdo, rodeados de vidrio esmerilado y de ubicación periférica. No se observa derrame pleural. Aorta torácica y arteria pulmonar de calibre conservado. Aterosclerosis aórtica y de arterias coronarias. Corazón de tamaño normal. Linfonodos hiliares levemente aumentados de tamaño, menores de 10 mm. No se observan adenopatías mediastínicas. En la circulación pulmonar no se observan evidentes defectos de llene que sugieran trombos. Linfonodos cervicales inferiores axilares normales. Estructura ósea sin lesiones destructivas o infiltrativas.

Impresión:
Resolución de los focos de condensación derechos. Aparición de focos de condensación en el lóbulo superior izquierdo. Enfisema pulmonar. Aterosclerosis aórtica y coronaria.